Descripción de hallazgos:
En la base de el corazón persiste una colección, de leve mayor tamaño que lo visualizado en examen del 12 de abril. Su densidad corresponde a contenido hemático. En este examen sin uso de contraste no es posible definir si existe aún comunicación con el ventrículo izquierdo. El corazón se observa difusamente aumentado de tamaño, especialmente ambas aurículas. Prótesis valvulares No se observa derrame pericárdico. El derrame pleural bilateral ha aumentado, se observa simétrico y sin signos de loculacón, En el parénquima han disminuido las opacidades con relleno alveolar que se visualizabann en estudio anterior, especialmente en el lóbulo medio e inferior derechos. No se observan linfonodos mediastínicos aumentados de tamaño. Tubo de traqueostomía bien situado. Líquido libre intraabdominal perihepático y periesplénico.